TC DE TÓRAX

HALLAZGOS:
Árbol tráqueo-bronquial principal permeable. No se observan imágenes de condensación ni nódulos. Superficies pleurales y pericardio sin alteraciones. Corazón de tamaño normal. Grandes vasos mediastínicos de calibre y trayecto conservado. El tronco de la arteria pulmonar mide 23 mm. No se observan linfonodos mediastínicos aumentados de tamaño. Timo de tamaño normal para la edad. Esqueleto torácico sin lesiones. Catéter venoso subclavio izquierdo con extremo en vena cava superior.

IMPRESIÓN:
Examen sin hallazgos de significado patológico.